TOMOGRAFÍA COMPUTADA DE TÓRAX
HALLAZGOS: Tráquea y bronquios principales permeables. Estructuras vasculares mediastínicas de trayecto y calibre normal. Escasas placas calcificadas en las paredes aórticas. Corazón de tamaño normal. Pericardio fino. Calcificaciones en el anillo valvular mitral y plano valvular aórtico. Nódulo sólido de 5 mm de diámetro en el segmento basal posterior del lóbulo inferior derecho (imagen 276). No se observa lesión ósea. Acentuación de la cifosis dorsal. Espondilosis dorsal.
IMPRESIÓN: Sin evidencia de tumor en parrilla costal. Pequeño nódulo pulmonar de naturaleza indeterminada.